Descripción de hallazgos:
Árbol tráqueo-bronquial principal permeable. Grandes vasos mediastínicos de trayecto normal, con tronco pulmonar de diámetro de 30 mm. Calcificaciones parietales en tronco braquiocefálico, arteria subclavia izquierda, aorta ascendente, descendente y coronarias. No se observa linfonodos mediastínicos aumentados de tamaño. Bronquiectasias quísticas, calcificaciones y atelectasia cicatricial completa del LSD. Adyacente a estas, en el segmento superior del lóbulo inferior derecho, se identifica nódulo de contornos irregulares con retracción del parénquima adyacente y calcificaciones dispersas en su interior, mide 14 x 19 mm. Bronquiectasias cilíndricas en el segmento medial del lóbulo medio y atelectasia parcial de dicho lóbulo. Sin imágenes de condensación. Engrosamiento septal intralobulillar periférico a nivel de segmentos basales del LID, asociado a bronquiolectasias por tracción aisladas. Derrame pleural derecho moderado. Corazón de tamaño aumentado. Leve cantidad de líquido pericárdico Marcapaso en región torácica izquierda, con electrodo continuo con extremo distal en ventrículo derecho. Cambios degenerativos de columna dorsal. Pequeños cálculos calcificados en el lumen de la vesícula.

Impresión diagnóstica:
Atelectasia cicatricial del lóbulo superior derecho y atelectasia parcial del lóbulo medio. Nódulo pulmonar en LID de naturaleza indeterminada. Derrame pleural derecho moderado. Algunos signos de compromiso intersticial pulmonar basal derecho. Cardiomegalia. Calcificaciones aórticas, coronales y de vasos supraaórticos. Colelitiasis.